Informe de TC de tórax

Hallazgos:
Árbol traqueo-bronquial principal permeable. Persisten tenues opacidades en vidrio esmerilado y engrosamiento septal en lóbulos superiores, sin cambios significativos. Enfisema centrolobulillar en lóbulos superiores sin cambios significativos. Atelectasia parcial del lóbulo inferior izquierdo, predomina en segmentos basales, sin cambios. Se mantiene sin cambios engrosamiento hiperdenso de las hojas pleurales y leve derrame pleural a izquierda. Aneurisma sacular de la aorta a nivel del istmo sin variación. Ateromatosis calcica de aorta torácica y arterias coronarias. Corazón de tamaño normal. Signos de espondilosis dorsal.

Impresión:
Leve enfisema pulmonar y pequeños focos de condensación, sin variación. No se demostró nódulos pulmonares. Signos de pleurodesis y leve derrame a izquierda, estables.